Descripción de hallazgos: Tráquea y bronquios principales permeables. En ambos campos pulmonares se observan múltiples nódulos, el mayor tamaño corresponde a un nódulo espiculado de 18 mm, en el lóbulo superior derecho que produce discreta retracción de la pleura y tejido pulmonar adyacente, hay algunos nódulos cavitados en este mismo lóbulo. Atelectasia cicatricial parcial del lóbulo medio y língula asociada a múltiples bronquiectasias cilíndricas. Opacidades de impactación mucosa bronquial de aspecto en árbol en brote, de predominio en ambos lóbulos inferiores. Aorta y arteria pulmonar permeables de calibre conservado, existe hipertrofia de las arterias bronquiales y algunas colaterales transpleurales, hacia lóbulo superior derecho. No hay derrame pleural ni pericárdico. Las imágenes de abdomen superior muestran glándulas supra renales de aspecto normal. No se demostró lesiones óseas de carácter destructivo.
Impresión: Múltiples nódulos pulmonares, algunos de ellos cavitados, asociados a opacidad en árbol en brote, como primera posibilidad plantean manifestación pulmonar de infección por micobacterio, se sugiere controlar con tomografía computada a lo largo del tratamiento, pues no se puede descartar una lesión neoplásica. Hipertrofia de arterias bronquiales. Bronquiectasias del lóbulo medio y língula, asociada a atelectasia cicatricial lobar.